TC de tórax
Hallazgos: Cáncer de recto operado, metástasis hepáticas operadas, quimioterapia. Se compara con tomografía de marzo de 2019. Hallazgos. Tráquea y bronquios fuentes permeables. Persiste atelectasia cicatricial parcial del lóbulo superior derecho, con bronquiectasias cilíndricas, así como en el segmento superior del lóbulo inferior derecho. La condensación de márgenes irregulares en este último segmento rodeada de nódulos satélite no ha variado significativamente respecto de examen previo, aunque es de mayor tamaño que en examen basal de julio de 2018 y han aumentado de tamaño y número algunas imágenes endobronquiolares a este nivel. No se observa nódulos pulmonares de morfología sospechosa ni derrame pleural. De línea leve enfisema pulmonar centrolobulillar. Cisura accesoria en el lóbulo inferior derecho, como variante anatómica. Grandes vasos mediastínicos permeables. Reservorio de quimioterapia subcutáneo pectoral derecho, con extremo de catéter en vena cava superior. Menor calibre de la desembocadura de la vena braquiocefálica izquierda en la vena cava superior. Placas de ateroma calcificadas y no calcificadas parietales aórticas, de superficie irregular. Corazón de tamaño normal, no se observa derrame pericárdico. No se identificaron adenopatías hiliares ni mediastínicas. Sin lesiones óseas de carácter agresivo. Línea nódulo hipodenso tiroideo izquierdo.
Impresión diagnóstica: Sin evidencia de diseminación secundaria. Leve aumento del compromiso bronquiolar del lóbulo inferior derecho.